TC DE TÓRAX
HALLAZGOS: Tráquea y bronquios principales permeables, la cual se observa de similar calibre respecto tomografía previa. El engrosamiento parietal traqueal tampoco muestra variaciones significativas. El estudio en espiración demuestra un colapso de al menos un 90% del lumen traqueal en sus tercios medio y distal. También se observa significativo colapso de la vía aérea en bronquios fuente derecho e izquierdo durante la espiración. Volumen pulmonar total medido por método semiautomático (Pulmo 3D) en inspiración es de 6585 ml y3680 ml en espiración. Las calcificaciones dendritiformes en ambas bases pulmonares mayor a derecha y los pequeños nódulos no mayores de 2 mm bilaterales persisten sin cambios. No han aparecido focos de condensación ni derrame pleural. Calcificación pleural anterior izquierda estable. Corazón de tamaño normal. Calcificaciones en arterias coronarias. Aorta de calibre y trayecto normales, con ateromatosis cálcica marginal. No se observan adenopatías mediastínicas, hiliares ni axilares. Linfonodos retrocrurales de hatsa 8 mm, estables. Esqueleto torácico sin lesiones infiltrativas evidentes. Pared torácica anterior sin cambios inflamatorios actuales.
IMPRESIÓN DIAGNÓSTICA: Control de enfermedad inflamatoria de la vía aérea traqueo-bronquial, con signos de traqueobroncomalacia. Resto estudio sin cambios.